HALLAZGOS: Arbol tráqueo bronquial principal permeable. No se observa focos de condensación ni nódulos de aspecto sospechoso. No se observa derrame pleural. Linfonodos mediastínicos de tamaño normal. Grandes vasos mediastínicos de calibre conservado. Cámaras cardíacas de tamaño normal. Esqueleto óseo sin alteraciones relevantes.
IMPRESIÓN DIAGNÓSTICA: Examen sin hallazgos patológicos.